Descripción de hallazgos: Tráquea y bronquios principales permeables. Bronquiectasias y lesiones cavitadas de aspecto secuelar en el lóbulo superior izquierdo. Focos de condensación bilaterales, mayores en los lóbulo superior e inferior izquierdos con nódulos centrolobulillares en árbol en brote. Enfisema centrolobulillar moderado a derecha. Superficies pleurales y pericardio sin alteraciones. Corazón de tamaño normal. Grandes vasos mediastínicos de trayecto y calibre normales. Adenopatías paraaórticas y subaórticas de hasta 13mm de diámetro menor. Esqueleto torácico sin lesiones traumáticas ni infiltrativas evidentes.
Impresión: Bronquiectasias y lesiones cavitadas de aspecto en el lóbulo superior izquierdo de aspecto secuelar sugerentes de TBC. Focos de condensación bilaterales, mayores en los lóbulo superior e inferior izquierdos de aspecto inflamatorio-infeccioso, considerar TBC. Moderado enfisema centrolobulillar a derecha. Adenopatías mediastínicas.